TC de tórax

Descripción de hallazgos:
Árbol tráqueo-bronquial principal permeable. Persisten en ambos campos pulmonares áreas de retículo intralobulillar, bronquiolectasias por tracción y panalización, de distribución periférica, con gradiente ápico basal, con leve progresión del compromiso en los lóbulos inferiores. Ha aparecido una opacidad peribroncovascular en vidrio esmerilado con algunas áreas de relleno alveolar en segmento posterior del lóbulo superior derecho. Leve enfisema paraseptal y centrolobulillar bilateral, mayor en lóbulos superiores. Leve derrame pleural izquierdo y laminar a derecha. Corazón de tamaño normal. Moderado derrame pericárdico. Grandes vasos mediastínicos de trayecto y calibre normal. Ateromatosis aórtica y coronaria. No se observa linfonodos mediastínicos aumentados de tamaño. No se observan lesiones óseas destructivas. Reservorio en pared torácica anterior derecha con catéter con extremo en aurícula derecha.

Impresión:
Focos de relleno alveolar y en vidrio esmerilado en lóbulo superior derecho, no visibles en estudio previo, posiblemente de naturaleza inflamatoria - infecciosa. Leve derrame pleural izquierdo y laminar a derecha. Moderado derrame pericárdico. Signos de enfermedad pulmonar difusa con patrón de UIP, con leve progresión en lóbulos inferiores. Enfisema pulmonar. Ateromatosis aórtica y coronaria.